Tomografía computada de tórax

Hallazgos:
Se obtuvo representación adecuada del territorio arterial pulmonar con la inyección de contraste endovenoso. Hay moderado artefacto de movimiento respiratorio. El tronco de la arteria pulmonar mide 30 mm., y se encuentra permeable al igual que las ramas principales intra-pulmonares, no hay defectos de llene que sugieran trombo. Condensación de los segmentos basales de ambos lóbulos inferiores, asociadas a algunas imágenes de tapón mucoso de bronquio de nivel segmentario y subsegmentario. Derrame pleural bilateral de moderada cuantía sin realce de las hojas pleurales. Pequeñas opacidades de aspecto atelectásico en ambos lóbulos superiores. Vía aérea central permeable. Sonda en el esófago torácico con su extremo distal dirigido hacia el abdomen. Aorta torácica de calibre normal. No hay derrame pericárdico.

Impresión:
Sin evidencias de tromboembolismo. Condensación bilobar, derrame pleural bilateral.